Tomografía computada de tórax

Hallazgos:
Árbol tráqueo-bronquial principal permeable. No se observa imágenes de condensación ni nódulos pulmonares sospechosos. Superficies pericárdica y pleurales sin alteraciones. Corazón de tamaño normal. Grandes vasos mediastínicos de calibre y trayecto normales. No se identifican linfonodos mediastínicos mayores a 10 mm. Esqueleto óseo sin lesiones óseas destructivas. Reservorio en región pectoral izquierda y catéter con extremo distal en vena cava superior.

Impresión:
Examen sin evidencias de diseminación torácica.